Informe de TC de tórax

Hallazgos:
Adecuada opacificación de aorta torácica la que se observa permeable y de calibre conservado con ateromatosis difusa. No se observan signos de disección. Árbol tráqueo-bronquial principal permeable. Grandes vasos mediastínicos de trayecto y calibre normal. Pulmones bien insuflados, sin imágenes nodulares. Bandas atelectásica basal izquierda asociado a imágenes hipo ventilatorias en ambas bases pulmonares. No se observa derrame pleural. No se observa linfonodos mediastínicos aumentados de tamaño. Corazón de tamaño normal. Ateromatosis coronaria difusa. Dilatación aneurismatica fusiforme de la aorta abdominal infra renal de 42 mm de diámetro y 62 mm de longitud, parcialemtne trombosada

Impresión diagnóstica:
Ateroamtosis aortica y coronaria